Tomografía computada de tórax
Hallazgos: Árbol tráqueo-bronquial principal permeable. Grandes vasos mediastínicos de trayecto y calibre normal. Aorta ascendente de 32mm, descendente de 26mm y tronco arteria pulmonar 29mm de diámetro. Pulmones bien insuflados, sin imágenes de condensación. Bula de 12mm de diámetro en segmento anterior LSD. Nódulos calcificados de 5mm y 3mm en segmento anterior LID (imagen 159 y 152). Imagen residual calcificada de 10mm en segmento lateral LM (imagen 140). No se observa derrame pleural. Linfonodos hiliares derechos y subcarinales calcificados, adenopatias paraaórticas bajas de hasta 8 mm. Corazón de tamaño normal. Espondilosis dorsal
Impresión diagnóstica: Sin evidencia de compromiso pulmonar atribuible a vasculitis. Adenopatias paraaórticas. Nodulos pulmonares y adenopatias mediastínicas calcificados, sugerentes de enfermedad granulomatosa antigua. Espondilosis dorsal.